Tomografía computada de tórax
Descripción de hallazgos: Catéter de hemodiálisis en la región pectoral derecha, con extremo distal en aurícula derecha. Árbol traqueo-bronquial principal permeable. Pulmones adecuadamente insuflados, sin imágenes de condensación. Se identifica pequeños nódulos sólidos pulmonares derechos (imagen 121 y 123), el mayor de ellos de 3 mm entre el segmento anterior y posterior del lóbulo superior derecho. Atelectasias subsegmentarias bibasales. Superficies pleurales y pericardio sin alteraciones. Corazón de tamaño levemente aumentado. La arteria pulmonar se encuentra en el límite superior alto (mide 29 mm). Resto de grandes vasos mediastínicos de trayecto y calibre normales. Como variante anatómica se aprecia origen conjunto de la arteria carótida común izquierda y el tronco braquiocefálico. Ateromatosis cálcica leve en el arco aórtico. No se observan linfonodos mediastínicos aumentados de tamaño. Esqueleto torácico sin lesiones traumáticas ni infiltrativas evidentes. Espondilosis dorsal.
Impresión diagnóstica: Pequeños nódulos pulmonares inespecíficos. Atelectasias bibasales. Ateromatosis aortica.